Hallazgos:
Árbol traqueo-bronquial principal permeable. No han aparecido focos de condensación ni nódulos sospechosos. Superficies pleurales y pericárdica sin alteraciones. Corazón de tamaño conservado. Grandes vasos mediastínicos de trayecto y calibre normal. No se observan linfonodos mediastínicos mayores de 10 mm. No se identifican lesiones óseas de aspecto agresivo. Reservorio de quimioterapia en región pectoral derecha, con extremo distal del catéter en aurícula derecha, sin cambios. Persisten los nódulos tiroideos bilaterales, sin variación significativa.

Impresión diagnóstica:
Examen sin evidencia de diseminación torácica.